TC DE TÓRAX

DESCRIPCIÓN DE HALLAZGOS:
Traqueostomía,

IMPRESIÓN DIAGNÓSTICA:
Ascenso diafragmático derecho. Ha disminuido significativamente el derrame pleural bilateral, el cual actualmente es de cuantía leve, sin embargo, a izquierda presenta algunos contornos convexos, que sugieren loculación. Focos de condensación y atelectasia bibasales, mayor a derecha. Pequeño defecto hipodenso excéntrico en el lumen de la vena yugular derecha, que puede corresponder a pequeño trombo. Restantes vasos mediastínicos permeables y de calibre conservado, con extensas placas de ateroma calcificadas aórticas y en troncos supraaórticos. Corazón de tamaño conservado, con extensas calcificaciones coronarias. Leve cantidad de líquido pericárdico. Linfonodos mediastínicos levemente aumentados de tamaño, sin cambios significativos. Sonda enteral avanzada a abdomen. Catéter yugular izquierdo con extremo distal en vena cava superior. Esqueleto torácico sin lesiones destructivas. Foco esclerótico en escápula derecha, posiblemente foco de enostosis.